INFORME DE TC DE TÓRAX

HALLAZGOS:
Se logra adecuado contraste a nivel de arteria pulmonar y ramas segmentarias. No se observan defectos de llene sugerentes de trombos. Arteria pulmonar a nivel de la bifurcación de calibre normal. Cardiomegalia a expensas de cámaras cardiacas izquierdas. Hipertrofia de pared ventricular izquierda. No se observa desviación de septo , relación VD/VI menor a 1. Árbol tráqueo-bronquial principal permeable, con estenosis traqueal con un diámetro transverso menor de 5mm.en relación a aumento de tamaño de la tiroides Grandes vasos mediastínicos de trayecto y calibre normal. Ateromatosis aórtica y de arterias coronarias. No se observan imágenes de condensación. Nódulos bilaterales, el mayor de 7 mm en segmento basal anterior de LID, sin cambios respecto a estudio previo. No se observa derrame pleural. No se observa linfonodos mediastínicos aumentados de tamaño.

IMPRESIÓN:
Examen negativo para tromboembolismo pulmonar. Estenosis traqueal en relación a bocio. Cardiomegalia a expensas de cámaras cardiacas izquierdas Ateromatosis aórtica y de arterias coronarias Nódulos pulmonares bilaterales, de naturaleza indeterminada, sin cambios respecto a estudio previo.